Informe de TC de tórax
Hallazgos: Árbol traqueo-bronquial principal permeable. Pulmones adecuadamente insuflados, sin imágenes de nódulos mayores a 4 mm. Áreas mal definidas de vidrio esmerilado y pequeños focos de relleno alveolar en los segmentos basales del lóbulo inferior izquierdo y en língula inferior, compatibles con contusiones pulmonares. Finas atelectasias subsegementarias bibasales. No se observa derrame pleural. Corazón levemente aumentado de tamaño. No se observa derrame pericárdico. Grandes vasos mediastínicos de trayecto y calibre normales. No se observan linfonodos mediastínicos aumentados de tamaño. No se observa neumotórax ni neumomediastino. Diafragma continuo. Fractura de los arcos costales 5° a 9° izquierdos, en su aspecto lateral. La del 8° arco costal presenta una distracción del fragmento distal de 4 mm y la del 9° arcos costal una distracción de 2 mm; el resto sin distracción evidente. Fractura conminuta de rasgo principal oblicuo del cuerpo de la escápula izquierda y de la espina de la escápula, sin compromiso de la articulación gleno-humeral.
Impresión: Trauma torácico izquierdo, con foco de contusión pulmonar en los segmentos basales del lóbulo inferior izquierdo y en la língula inferior. Fractura conminuta de la escapula izquierda, sin compromiso de la articulación gleno-humeral. Fracturas de los arcos costales 5° a 9° izquierdos.